Hallazgos: Examen técnicamente adecuado, con buena opacificación de la arteria pulmonar y sus ramas. Defecto de llene endoluminal central en la rama arterial del segmento basal lateral del LID y otro en el segmento medial del lóbulo medio, compatibles con trombos. Tronco de la arteria pulmonar dilatado, mide 37mm de diámetro y dilatación de las ramas arteriales principales. Cámaras cardiacas aumentadas de tamaño, principalmente las cámaras izquierdas, con relación VD/VI < 1. Aorta de calibre normal con algunas placas ateromatosas calcificadas. No se observan linfonodos mediastínicos aumentados de tamaño. No se observa derrame pleural ni pericárdico. Árbol traqueo-bronquial principal permeable. Signos de fibrosis pulmonar caracterizados por engrosamiento reticular difuso, de predominio periférico y en lóbulos superiores, sin gradiente ápico basal. Escaso panal en la región lingular del LSI. No se observan imágenes de condensación ni nódulos de aspecto sospechoso.
Impresión: Tromboembolismo pulmonar de ramas segmentarias derechas. Signos de hipertensión pulmonar. Signos de fibrosis pulmonar sin características típicas de UIP. Cardiomegalia.